HALLAZGOS: Tráquea y bronquios principales permeables. Múltiples nódulos pulmonares, de distribución al azar, sugerente de metástasis. Se asocian a engrosamiento septal difuso que puede corresponder a linfangitis carcinomatosa o congestión pulmonar Derrame pleural laminar a izquierda. Corazón aumentado de tamaño a expensas de aurícula izquierda y ventrículo derecho. No se identifica derrame pericárdico. Dilatación del tronco de la arteria pulmonar, que mide 42 mm. Defectos de llene en ramas arteriales para los segmentos apical y anterior del lóbulo superior derecho, de aspecto reciente. Resto de los grandes vasos mediastínicos de trayecto y calibre conservados. No se observan linfonodos mediastínicos aumentados de tamaño. Fenómenos osteofíticos del arco posterior de las sexta costilla izquierda, por nódulos subpleural adyacente. Cambios degenerativos de la columna dorsal. Alambres de esternotomía continuos. Nódulos tiroideos hipodensos bilaterales
IMPRESIÓN: Múltiples nódulos pulmonares, compatibles con metástasis. Tromboembolismo pulmonar de aspecto reciente, de ramas para el lóbulo superior derecho, con signos de sobrecarga ventricular derecha. Engrosamiento septal bilateral, que puede corresponder a linfangitis carcinomatosa o congestión pulmonar. Dilatación del tronco de arteria pulmonar, compatible con hipertensión pulmonar. Cardiomegalia a expensas de aurícula izquierda y VD. Mínimo derrame pleural izquierdo. Fenómenos osteofíticos de la sexta costilla izquierda, de aspecto agresivo.